Tomografía computada de tórax
Descripción de hallazgos: Tráquea y bronquios principales permeables. En el parénquima pulmonar persisten los nódulos no calcificados de pequeño tamaño, de 4 mm. Segmento basal lateral izquierdo, dos nódulos de 3 mm. en segmento basal lateral del lóbulo inferior derecho y un nódulo de 2 mm. en el segmento anterior del lóbulo superior izquierdo, todos visibles en estudio previo y sin variaciones significativas. Estructuras vasculares mediastínicas de calibre normal. No se observa adenopatías mediastínicas. No se observa derrame pleural ni pericárdico.
Impresión: Control de nódulos pulmonares de pequeño tamaño, estables.